Tomografía computada de tórax

Hallazgos:
Árbol traqueo-bronquial principal permeable. No se observan imágenes de condensación, derrame pleural ni neumotórax. En el segmento basal posterior derecho se observa un área de retículo y bronquiectasias. Nódulo pulmonar calcificado de 5 mm en el segmento anterior del lóbulo superior izquierdo, con un componente que contacta la pleural visceral. No se observan linfonodos mediastínicos mayores a 10 mm. Grandes vasos mediastínicos de calibre normal, la aorta ascendente mide 26 mm y el tronco de la arteria pulmonar mide 21 mm. Corazón de tamaño normal. No se observa derrame pericárdico. Esqueleto óseo torácico sin lesiones significativas.

Impresión:
Fibrosis focal en LID. No observo lesiones pulmonares cavitadas.